Tomografía computada de tórax
Hallazgos: Tráquea y bronquios principales permeables. Nódulo sólido redondeado en el segmento medial del lóbulo medio, en contacto con la cisura menor, de 6 mm (imagen 197). No se observan focos de condensación. Bandas atelectásicas bibasales. No se identifica derrame pleural ni pericárdico. Corazón de tamaño normal. Grandes vasos mediastínicos permeables y de calibre conservado. Ateromatosis aórtica. Adenopatías paratraqueales superiores e inferiores derechas, paratraqueal inferior izquierda, subcarinal e hiliares derechas, algunas con calcificaciones puntiformes en su interior, la de mayor tamaño de 16 mm en el hilio derecho. Lesión esclerótica expansiva con reacción perióstica de tipo agresivo y pequeño componente de partes blandas del arco costal lateral de la 6° costilla derecha. Otra lesiones escleróticas más pequeñas en quinto y octavo arcos laterales derechos, del 11º y 12º arcos posteriores izquierdos y de la apófisis espinosa de T5. Secuelas de fracturas del noveno al 11º arco posteriores derechos. Focos escleróticos mal definidos en cuerpos vertebrales cervicales bajos, dorsales y lumbares, así como en el tercio proximal del cuerpo esternal. Lesión de densidad adiposa de 21 mm bien definida, en el 4° espacio intercostal derecho, otra de 4 mm de diámetro en el aspecto lateral del pectoral mayor derecho, posiblemente lipomas. Muy pequeño nódulo hipodenso tiroideo derecho.
Impresión: Adenopatías mediastínicas e hiliares derechas. Nódulo pulmonar del lóbulo medio, de naturaleza indeterminada. Ateromatosis aórtica.